Informe de TC de tórax
Hallazgos: Árbol tráqueo-bronquial principal permeable. Grandes vasos mediastínicos de trayecto y calibre normal. Pulmones bien insuflados, sin sombras de condensación. Nodulo de 2 mm en el segmento posterior del lobulo superior derecho. Nodulo de 3 mm en el segmento lateral del lobulo medio. Nodulo calcificado de 3 mm de diámetro en el segmento apicoposterior del lobulo superior izquierdo y segmento medial del lobulo medio. Ténue engrosamiento intersticial intralobulillar de distribución periférica a nivel de región posterior de ambos pulmones, de aspecto inespecifico. No se observa derrame pleural. No se observa linfonodos mediastinicos aumentados de tamaño. Corazón de tamaño normal. Estructura ósea sin alteraciones.
Impresión: Sin evidencias de lesión tumoral intratoracica. Pequeños nodulos pulmonares de naturaleza indeterminada. /addendum 5/7/2010 Addendum escrito por: Addendum: Se reevalúa examen a petición de medico tratante por aumento de volumen en pared toracica superior derecha. Se observa aumento de grosor del músculo pectoral mayor con gas en su espesor y aumento de densidad del tejido adiposo circundante. Este hallazgo es compatible con una miositis.